DESCRIPCIÓN DE HALLAZGOS:
Examen técnicamente adecuado, con buena opacificación de la arteria pulmonar y sus ramas. No se observan defectos de llene en el árbol arterial pulmonar compatibles con trombos. Tronco de la arteria pulmonar de 23 mm de diámetro. Cámaras cardiacas de tamaño conservado, con relación VD/VI < 1. Grandes vasos mediastínicos de calibre normal. Ateromatosis cálcica en aorta descendente No se observan linfonodos mediastínicos mayores a 10 mm de diámetro menor Superficies pericardicas sin alteraciones. Derrame pleural izquierdo de leve cuantía. Árbol traqueo-bronquial principal permeable. Se identifica en la periferia del LSI en el segmento lingular, una lesión cavitada que mide 37 x 39 x 42 mm de diámetro, con contenido hidroaereo, con pared de hasta 7mm , irregular , que realza periféricamente tras la administración de contraste. No amputa vasos pulmonares. Esta lesión contacta la pleura, sin evidenciar fenómenos erosivos de la costilla adyacente ni compromiso evidente del plano muscular extra pulmonar. Bandas atelectásicas basal izquierda. Esqueleto torácico sin lesiones traumáticas ni infiltrativas evidentes. Cambios postquirúrgicos de una gastrectomía parcial. Hígado presenta imagen hipodensa , en el segmento IV que mide 30 x 13 mm. Glándulas suprarrenales presentan nódulos sólidos bilaterales que miden 9 mm a derecha y 13 mm a izquierda.

IMPRESIÓN DIAGNÓSTICA:
Examen sin evidencias de tromboembolismo pulmonar. Los hallazgos descritos en relación al LSI pueden corresponder a una absceso pulmonar o una neumonía cavitada, pareciendo menos posible un proceso proliferativo. Correlacionar con antecedentes clínico y controlar. Derrame pleural izquierdo de leve cuantía. Nódulos suprarrenales bilaterales de naturaleza indeterminada, que se sugiere estudiar con técnica dirigida. Lesión hipodensa hepática que se sugiere estudiar en forma dirigida.